Tomografía computada de tórax

Descripción de hallazgos:
Vía aérea principal permeable. Algunas impactaciones mucosas en la vía aérea distal de la língula y lóbulo medio. No se observa focos de condensación ni nódulos pulmonares. Trazas de enfisema pulmonar centrolobulillar. No se observa derrame pleural. Pequeñas hernias diafragmáticas posteriores derechas con contenido adiposo. Grandes vasos mediastínicos permeables y de calibre conservado. Corazón con leve aumento de tamaño de las cámaras derechas, en este estudio no gatillado, no se observa derrame pericárdico. No se observa adenopatías. Reservorio de quimioterapia subcutáneo pectoral derecho con extremo de catéter insinuado en aurícula derecha. No se observa lesiones óseas de carácter agresivo. Leve aumento de tamaño difuso de la glándula tiroides, con pequeños nódulos hipodensos bilaterales.

Impresión diagnóstica:
Sin evidencia de diseminación torácica. Leve dilatación de cámaras cardíacas derechas. Bocio.